Hallazgos:
Tráquea y bronquios principales permeables, secuelas de lobectomía superior derecha. En el parénquima pulmonar sólo se observa una pequeña imagen nodular, de 1.5 mm de diámetro, presente en el segmento posterior donde el lóbulo inferior izquierdo, ya presente en estudio previo, sin variación. No se observa derrame pleural. Grandes vasos mediastinicos sin alteración significativa. No se observa adenopatías mediastínicas. Dilatación difusa del esófago torácico.

Impresión:
Control de Ca de páncreas, diminuto nodulo pulmonar del lóbulo inferior izquierdo, de aspecto más probablemente benigno y ya presente en estudio previo, sin variaciones.